Descripción de hallazgos:
Vía aérea principal permeable. Bronquiectasias cilíndricas en lóbulos superiores y língula. Focos de condensación que comprometen el segmento posterior del lóbulo superior derecho, la língula y en menor medida el segmento superior del lóbulo inferior izquierdo. Bandas parenquimatosas densas y fenómenos de retracción en el ápice pulmonar derecho y segmento anterior del lóbulo superior izquierdo de aspecto cicatricial. No se observa derrame pleural. Grandes vasos mediastínicos de calibre normal. Corazón de tamaño normal. Linfonodos mediastínicos de tamaño conservado.

Impresión diagnóstica:
Hallazgos compatibles con neumonia multifocal. Bronquiectasias bilaterales. Cambios cicatriciales pulmonares apicales bilaterales.